Informe de TC de tórax
Hallazgos: Lobectomía superior derecha, con bandas cicatriciales apicales. No se observa masas en relacion al muñón. Enfisema centrolobulillar y paraseptal de predominio apical bilateral, en algunas zonas asociado a fibrosis cortical. Árbol traqueo-bronquial principal permeable. No se observan linfonodos mediastínicos aumentados de tamaño. Corazón de tamaño normal. Grandes vasos mediastínicos de trayecto y calibre normales. Ateromatosis parcialmente calcificada de la aorta torácica y sus ramas principales. Cambios degenerativos de columna dorsal. Dilatación de la via biliar intra y extrahepatica. Lesion quistica en la cola del páncreas , de aproximadamente 2 cm de diámetro, que impresiona estar comunicada con el conducto pancreático principal . Nodulo de 12 mm de diámetro en el espesor del cuerpo pancreático, con densidad grasa.
Impresión: Cambios postquirúrgicos de lobectomía superior derecha según lo descrito, sin evidencias de recidiva tumoral. Enfisema centrolobulillar y parasepatal bilateral. Ateromatosis de aorta torácica y sus ramas principales. Dilatación de la via biliar. Lesion quistica pancreática que se sugiere estudiar con RM.